Antecedentes:
Obs neoplasia oculta.

Hallazgos:
Tráquea y bronquios permeables. Parénquima sin focos de condensación o nódulos sospechosos. Pleura normal. Aorta torácica y arteria pulmonar de calibre conservado. Corazón normal. Linfonodos hiliares y mediastínicos de tamaño normal. Esófago sin alteraciones. Cambios degenerativos de columna dorsal. Pared torácica sin lesiones. Pequeños nódulos tiroideos.

Impresión:
Sin hallazgos sugerentes de una enfermedad neoplásica en el tórax.